TC de tórax
Hallazgos: Examen técnicamente adecuado, con buena opacificación de la arteria pulmonar y sus ramas. No se observan defectos de llene en el árbol arterial pulmonar compatibles con trombos. Tronco de la arteria pulmonar de 20 mm de diámetro. Restantes vasos mediastínicos sin alteraciones. Cámaras cardiacas de tamaño conservado, con relación VD/VI < 1. Dilatación del esofago intratorácico, el cual en su segmento retrocrural presenta un aparente defecto de su pared anterior que se acompaña de una pequeña colección adyacente de 24 mm de diámetro y leve neumomediastino, este último extendiéndose hasta los planos intermusculares cervicales, predominantemente a derecha. No se observan linfonodos mediastínicos aumentados de tamaño. Derrame pleural bilateral de leve cuantía, algo mayor a izquierda, que se acompaña de atelectasias pasivas bilaterales. Parénquima pulmonar sin imágenes de condensación ni nódulos. Árbol traqueo-bronquial principal permeable. Esqueleto torácico sin lesiones.
Impresión: Examen sin evidencias de tromboembolismo pulmonar. Perforación esofágica intratorácica distal con pequeña colección adyacente y leve neumomediastino. Derrame pleural bilateral con atelectasias pasivas bibasales.